Tomografía computada de tórax

Descripción de hallazgos:
Árbol traqueo-bronquial principal permeable. Engrosamiento difuso de las paredes bronquiales y bronquiolares bilaterales. Secreciones en tráquea y bronquio principal derecho. Enfisema paraseptal y centrolobulillar predominantemente hacia los lóbulos superiores. Bronquiectasias aisladas en el lóbulo medio. Leve reticulado subpleural bilateral que predominan la regiones medias y superiores. No se observan áreas en vidrio esmerilado ni focos de condensación. No se observan nódulos pulmonares mayores de 4 mm. Superficies pleurales y pericardio sin alteraciones. Corazón de tamaño normal. Grandes vasos mediastínicos de trayecto y calibre normales. Placas de ateromas calcificadas en el arco aórtico y arterias coronarias. Linfonodos mediastínicos levemente aumentados de tamaño. Esqueleto torácico sin lesiones traumáticas ni infiltrativas evidentes.

Impresión diagnóstica:
Enfisema pulmonar. Signos inflamatorios bronquiales y bronquiolares. Reticulado subpleural bilateral inespecífico. Ateromatosis aorto-coronaria.